TC de tórax
Descripción de hallazgos: Árbol traqueo-bronquial principal permeable. Focos de condensación a nivel del segmento posterior del lóbulo superior derecho, segmentos superior y posteriores del lóbulo inferior derecho, asociado a atelectasia es estos últimos. También se observan focos de relleno alveolar en la língula y segmentos superior y posterior de este lóbulo inferior izquierdo. No se observan nódulos sospechosos. Superficies pleurales y pericardio sin alteraciones. Corazón de tamaño aumentado. Grandes vasos mediastínicos de trayecto y calibre normales. No se observan linfonodos mediastínicos aumentados de tamaño. Tiroides aumentada de tamaño.
Impresión diagnóstica: Múltiples focos de condensación bilaterales, asociado a atelectasia de los segmentos posteriores del lóbulo inferior derecho. Aumento de tamaño de cavidades cardiacas Aumento del diámetro de la arteria pulmonar que puede ser secundarioa a HTP